Informe de TC de tórax

Hallazgos:
Arbol tráqueo bronquial principal permeable. No se observan imágenes de condensación ni nódulos de aspecto sospechoso. No se observa derrame pleural. Pericardio sin alteraciones. Corazón de tamaño normal. Prótesis valvular aórtica. Grandes vasos mediastínicos de trayecto y calibre conservados. Reservorio de quimioterapia en el espacio subcutáneo de la región pectoral izquierda con catéter venoso central cuyo extremo distal se ubica en vena cava superior. No se observan linfonodos mediastínicos aumentados de tamaño. A nivel del noveno arco costal derecho se identifica lesión esclerótica asociado a componente de partes blandas, el cual presenta discreto mayor tamaño respecto a estudio previo, compatible con implante secundario.

Impresión diagnóstica:
Control de cáncer gástrico etapa IV con implante secundario a nivel del noveno arco costal derecho, de discreto mayor tamaño respecto a estudio previo.